Descripción de hallazgos:
Árbol tráqueo-bronquial principal permeable. Grandes vasos mediastínicos de trayecto y calibre normal. Ateromatosis cálcica de la aorta torácica Derrame pleural bilateral de moderada cuantía levemente mayor a derecha, asociado a atelectasia y condensación de los segmentos dependientes. No se observa realce pleural con el uso de medio de contraste. No se observa linfonodos mediastínicos aumentados de tamaño. Corazón de tamaño normal. Catéter transesofágico avanzado a abdomen.

Impresión:
Derrame pleural bilateral levemente mayor a derecha, asociado a atelectasia y condensación de los segmentos dependientes.